INFORME DE TC DE TÓRAX
DESCRIPCIÓN DE HALLAZGOS: No se observa imagen categórica de trombo. Las arterias segmentarias de ambos lobulos inferiores presentan escaso contraste por entrada de sangre no constrastada desde el territorio esplácnico. Tronco de la arteria pulmonar de calibre normal. Relacion VD/VCI menor a 1. Pulmones bien insuflados, sin sombras de condensación ni nódulos. No se observa derrame pleural. No se observa linfonodos mediastínicos aumentados de tamaño. Corazón de tamaño normal.
IMPRESIÓN DIAGNÓSTICA: Examen sin signos de tromboembolía pulmonar.